Descripción de hallazgos:
Tráquea y bronquios principales de calibre normal, permeables. No se identifican lesiones nodulares pulmonares ni áreas de condensación. No hay evidencias de derrame pleural. Corazón de tamaño normal. Arteria pulmonar de calibre normal. Aorta de calibre normal, con pequeñas placas de ateroma calcificadas en el cayado. Vena cava superior y tronco vasculares supraaórticos de calibre normal. No se identifican adenopatías en mediastino ni axilares. No se observan lesiones óseas. Cambios degenerativos de la columna dorsal.

Impresión:
Examen sin evidencias de compromiso metastásico por su enfermedad. Leve ateromatosis aórtica.